Hallazgos: Árbol traqueo-bronquial principal permeable, con presencia de algunas secreciones. No se observa imágenes de condensación. Enfisema centrolobulillar y paraseptal, de predominio en lóbulos superiores. Algunos nódulos pulmonares sólidos bilaterales en el segmento apical del LSD y apicoposterior de LSI, que miden 3 mm (imagen 92, 98 y 77). Nódulo en vidrio esmerilado de 14 mm ubicado en el segmento posterior del LSD (Imagen 118) y otras pequeñas opacidades de vidrio esmerilado perifericas en el mismo segmento. Opacidad nodular peribronquial en el segmento basal lateral de LID (Imagen 254) Leve retículo basal bilateral y dilatación bronquial aislada en el lóbulo inferior derecho. Superficies pleurales y pericardio sin alteraciones. Corazón de tamaño normal. Grandes vasos mediastínicos de calibre y trayecto conservados. Ateromatosis cálcica aortica y de vasos supraórticos. No se observa linfonodos mediastínicos ni axilares aumentados de tamaño. El esófago se observa de grosor conservado en este estudio. Esqueleto torácico sin lesiones traumáticas ni infiltrativas evidentes. Reservorio de quimioterapia en región pectoral izquierda, con extremo distal en vena braquiocefálica izquierda.
Impresión diagnóstica: Nódulos pulmonares bilaterales de naturaleza indeterminada. Leve enfisema pulmonar. Ateromatosis cálcica aórtica. Se sugiere controlar.